TC de tórax
Hallazgos: Tráquea y bronquios de calibre normal, permeables. No se observan focos de condensación o nódulos mayores de 4 mm. Superficies pleurales normales. Corazón de tamaño normal. Calcificación en el anillo mitral. Arteria pulmonar de calibre conservado. Aorta de calibre normal. Tiroides aumentada de tamaño, con densidad heterogénea. No se observan adenopatías mediastínicas o hiliares. Disminución de tamaño de las adenopatías axilares izquierdas y retropectorales descritas en el estudio anterior, p.ej. una de ellas retropectoral que medía 9 mm, mide 6 mm. No se han agregado lesiones óseas.
Impresión diagnóstica: Disminución de tamaño de las adenopatías retropectorales y axilares izquierdas.